TOMOGRAFÍA COMPUTADA DE TÓRAX

HALLAZGOS:
Árbol tráqueo bronquial principal permeable. No se observan imágenes de condensación. Pequeñas bandas atelectásicas subsegmentarias bibasales, LM y segmento anterior del LSD, sin cambios. Nódulo sólido de 6 mm en el segmento basal antero medial del LII (Imagen 124), sin cambios. Nódulo densamente calcificado de 4 mm en el segmento superior del LID (Imagen 77). No hay nuevos nódulos pulmonares. Tenue enfisema centro lobulillar de ambos lóbulos superiores, e imagen quística de 10 mm del lóbulo medio, de carácter inespecífico, sin cambios. Superficie pleural y pericardio sin alteraciones. Corazón de tamaño normal. Ateromatosis de arterias coronarias. Grandes vasos mediastínicos de trayecto y calibre conservado. Placas ateromatosas calcificadas de arco aórtico. Arteria pulmonar mide 23 mm. No se observan linfonodos mediastínicos aumentados de tamaño. Linfonodos calcificados del hilio derecho. Signos de esófago entero anastomosis. Foco enostósico de escápula derecha mide 6 mm, de aspecto no agresivo, sin cambios.

IMPRESIÓN:
Nódulo pulmonar de LII, estable. Granuloma calcificado en LID con ganglios de drenaje calcificados, compatible con enfermedad granulomatosa antigua. Ateromatosis aórtica y de vasos coronarios.